HALLAZGOS: Tráquea y bronquios de calibre normal, permeables. Cambios postquirúrgicos de metastasectomía en segmento apicoposterior en lóbulo superior izquierdo, no identificando el nódulo pulmonar visible en estudios previos. Bandas parenquimatosas del lóbulo superior izquierdo en sitio quirúrgico, de aspecto cicatricial. Pequeños nódulos de 4 y 3 mm en segmentos superior y basal lateral del lóbulo inferior derecho respectivamente, sin cambios significativos de tamaño (visibles en estudio disponible del 2016). No se han agregado nuevos nódulos pulmonares. No se observa derrame pleural. Pericardio sin alteraciones. Corazón de tamaño normal. Grandes vasos mediastínicos de calibre y trayecto conservado. Reservorio de quimioterapia en región pectoral izquierda, con catéter venoso con extremo distal en aurícula. No se han agregado adenopatías mediastínicas ni hiliares. Esqueleto torácico sin lesiones infiltrativas evidentes. Cambios degenerativos de la columna dorsal. Nódulos tiroideos derechos, con uno de mayor tamaño de hasta 7 mm y aumento de volumen del lóbulo tiroideo derecho. Hernia hiatal por deslizamiento. Resto del examen sin variaciones que consignar respecto de controles previos.
IMPRESIÓN: Control Ca de colon operado con resección de metastasectomía pulmonar. Pequeños nódulos pulmonares derechos, estables. Nódulos tiroideos derechos. Hernia hiatal.